TC DE TÓRAX

DESCRIPCIÓN DE HALLAZGOS:
Árbol traqueo-bronquial principal permeable. Nódulo pulmonar sólido de 5 mm en el LII (imagen 241). Nódulo pulmonar sólido de 5 mm en el LID (imagen 221). Dos nódulos solidos de 3 mm en el LII (imagen 235). Bronquiectasias en el segmento anterior de LSD asociadas a bandas fibrosas. Bronquiectasias cilíndricas en lóbulo medio y segmentos basales de ambos lobulos inferiores. No se observa condensación, derrame pleural ni neumotórax. Superficies pleurales y pericardio sin alteraciones. Corazón de tamaño normal. Grandes vasos mediastínicos de trayecto y calibre normales. Aorta descendente con algunas placas calcificadas. Linfonodos subcarinales, hiliares derechos y pretraqueales calcificados. No se observan linfonodos mediastínicos mayores a 10 mm. Espondilosis dorsal, esqueleto torácico sin lesiones.

IMPRESIÓN:
Nódulos pulmonares estables en tamaño. Bronquiectasias bilaterales. Ateromatosis aórtica.